TOMOGRAFÍA COMPUTADA DE TÓRAX

HALLAZGOS:
El árbol traqueo bronquial principal se observa permeable. Adenopatías hiliares y mediastínicas bilaterales. Las adenopatías mediastínicas incluyen los grupos paratraqueales superiores e inferiores bilaterales, aortopulmonares y subcarinales. Se observa focos de condensación en ambos lóbulos inferiores, lóbulo medio y segmento lingular inferior, asociado a algunas áreas de atenuación en vidrio esmerilado. Los focos de condensación son de distribución peribroncovascular y periféricos. Derrame pleural bilateral laminar.

IMPRESIÓN:
El diagnóstico diferencial del conjunto de hallazgos descritos incluye sarcoidosis versus desorden linfoproliferativo, si bien el compromiso pulmonar es inusual para ambas entidades. Otra posibilidad es un cuadro infeccioso.